Hallazgos:
Examen limitado por artefacto de movimiento respiratorio y cardiaco. Vía aérea principal permeable. Atelectasia parcial bibasal y del lóbulo medio y atelectasias subsegmentarias en língula. En lóbulo superior derecho se observa tres nódulos de 3 mm (img 43, 46 y 56). Nódulo de 4 mm en el segmento apicoposterior del lóbulo superior izquierdo (img 62). Bronquiolectasias periféricas aisladas en el lóbulo medio. Engrosamiento septal bilateral. Leve derrame pleural bilateral. Corazón aumentado de tamaño. Calcificaciones coronarias y en plano valvular mitral. El tronco de la arteria pulmonar se encuentra aumentado de calibre, mide 35 mm. La aorta ascendente se encuentra dilatada, mide 42 mm. Calcificaciones de la pared aórtica. Trayectos de vasos supraaórticos elongados. Linfonodos cervicales inferiores y mediastínicos aumentados de tamaño hasta 19 mm en la región subcarinal, algunos con pequeñas calcificaciones. Acuñamiento del cuerpo de la 6ta vértebra torácica.

Impresión:
Atelectasias bilaterales. Leve derrame pleural bilateral. Signos de edema intersticial. Pequeños nódulos pulmonares bilaterales de naturaleza indeterminada. Adenopatías cervicales inferiores y mediastínicas. Dilatación de aorta ascendente y de arteria pulmonar. Cardiomegalia. Aplastamiento de 6ta vértebra torácica.